Hallazgos:
Examen limitado por artefacto de movimiento. Vía aérea principal permeable. No se observa foco de condensación. Las opacidades del lóbulo superior derecho en su segmento posterior actualmente corresponden a bronquiectasias y algunos nódulos centrolobulillares, de menor cuantía. Aéreas de opacidades reticulares bibasales y bronquiectasias por tracción con sin cambios significativos. Cambios postquirúrgicos de lobectomía superior izquierda sin cambios respecto a estudio previo, en especial no se identifica masas en relación a éstos. Nódulo sólido de 5 mm en relación a la cisura menor (imagen 148) y nódulos en borde pericárdico del lóbulo inferior izquierdo (imágenes 108 y 146) de hasta 6 mm, sin cambios en tamaño. Superficies pleurales sin alteraciones. No se observa derrame pericárdico. Corazón de tamaño normal. Adenopatías hiliares derechas de mayor tamaño (18 versus 16 mm). Adenopatías paratraqueal inferior derecha y subaórtica sin variaciones significativas. Esta última comprime la vena pulmonar inferior izquierda. El resto de los vasos mediastínicos son de trayecto y calibre conservado. El tronco de la arteria pulmonar mide 30 mm. de diámetro. Ateromatosis cálcica del arco aórtico, arterias coronarias y carótidas comunes. Esqueleto torácico sin evidencias de lesiones traumáticas o infiltrativas. Bocio multinodular intratorácico de similar tamaño que estudio previo.

Impresión diagnóstica:
Control de cáncer pulmonar operado. Nódulos pulmonares bilaterales sin cambios significativos respecto a examen previo. Signos inflamatorios de la vía aérea pequeña en LSD. Aumento de tamaño de adenopatías hiliares derechas. Adenopatías mediastínicas sin variaciones. Bocio multinodular sin cambios. Ateromatosis aórtica, de las arterias coronarias y de ambas carótidas.